Informe de TC de tórax

Hallazgos:
Árbol traqueo bronquial principal permeable. Enfisema de predominio centrolobulillar, en mayor medida hacia el ápice pulmonar derecho. No se observa nódulos mayores de 4 mm de diámetro. Superficies pleurales y pericárdicas sin alteraciones. Corazón de tamaño normal. Grandes vasos mediastínicos de calibre y trayecto conservado. Calcificaciones parietales aórticas. No se observa linfonodos mediastínicos mayores a 10 mm de diámetro menor. Pequeña hernia hiatal por deslizamiento, con leve ascenso del fondo gástrico. No se observa lesiones traumáticas ni destructivas evidentes. Pequeños nódulos mamarios izquierdos de hasta 8 mm, inespecíficos. Lesiones focales hepáticas hipodensas, de hasta 18 mm, no caracterizables en este estudio. Colelitiasis. Quistes renales bilaterales y nódulo hiperdenso en el polo superior de riñón izquierdo de 9 mm.

Impresión diagnóstica:
Enfisema pulmonar. Pequeña hernia hiatal. Ateromatosis aórtica Colelitiasis.